Informe de TC de tórax

Descripción de hallazgos:
Artefactos de movimiento respiratorio. Dilatación fusiforme de toda la aorta ascendente, de hasta 56 mm de diámetro en la aorta ascendente proximal, recobrando su calibre habitual en forma progresiva desde el cayado aórtico, donde mide de 37 mm de diámetro, hacia distal. La aorta descendente intratorácica mide 25 mm de diámetro. No se identifica signos de rotura inminente, disección ni hematomas en este estudio. Tronco de la arteria pulmonar de 25 mm de diámetro. Corazón de tamaño normal. Linfonodos mediastínicos de tamaño normal. Superficies pleurales y pericardio sin alteraciones. Árbol traqueo-bronquial principal permeable. Leve engrosamiento bronquial de predominio central asociado a algunas impactaciones mucosas y tenues imágenes de relleno alveolar peribronquiales. No se observa imágenes de condensación ni nódulos pulmonares mayores de 6 mm. Mínimos enfisema paraseptal. Esqueleto torácico sin lesiones infiltrativas.

Impresión:
Aneurisma de la aorta ascendente. Signos de bronquiolitis infecciosa. Mínimo enfisema paraseptal.